Informe de TC de tórax
Hallazgos: Se logra adecuada representación del tronco de la arteria pulmonar y sus ramas. No se observan defectos de llene sugerentes de trombos. Tronco de arteria pulmonar de calibre en rango normal, mide 25mm de diámetro. Dilatación de las arterias pulmonares derecha e izquierda las cuales miden 23 y 26 mm respectivamente. La relación ventrículo derecho/ventrículo izquierdo es menor a 1. No se observa dilatación de arterias bronquiales. Árbol tráqueo-bronquial principal permeable. Pulmones bien insuflados, sin sombras de condensación ni nódulos. Algunas densidades lineales de aspecto residual en ambos lóbulos superiores. No se observa derrame pleural. Adenopatías mediastínicas paratraqueales, subcarinales y en ventana aortopulmonar de hasta 17mm de diámetro. Corazón de tamaño normal. Aorta torácica de calibre conservado, con algunas placas de ateroma con pequeñas calcificaciones. Aumento difuso de tamaño de la glándula tiroides de aspecto heterogéneo con gruesas calcificaciones bilaterales.
Impresión diagnóstica: Examen negativo para TEP. Hallazgos compatibles con hipertensión pulmonar. Adenopatías mediastínicas de aspecto inespecífico. Bocio difuso, que se sugiere estudiar de forma dirigida.